Descripción de hallazgos:
Árbol tráqueo bronquial principal permeable, con escasas secreciones. Sin imágenes de condensación ni nódulos pulmonares mayores a 5 mm. Algunos opacidades centrolobulillares mal definidas asociadas a moderado enfisema centrolobulillar y leve paraseptal, de predomino en lóbulos superiores. Superficies pleural y pericárdica sin alteraciones. Corazón de tamaño normal. Grandes vasos mediastínicos de calibre y trayecto normales. Adenopatía paratraqueal inferior derecha de 12 mm. No se observa otros linfonodos mediastínicos aumentados de tamaño. Esqueleto torácico sin lesiones infiltrativas evidentes. Cambios degenerativos dorsales multisegmentarios.

Impresión diagnóstica:
Enfisema pulmonar y densidades centrolobulillares compatibles con bronquiolitis respiratoria asociada a hábito tabáquico. Linfonodo mediastínico paratraqueal derecho levemente aumentada de tamaño.